Tomografía computada de tórax
Descripción de hallazgos: Árbol traqueo-bronquial principal permeable. Pulmones adecuadamente insuflados, pequeñas atelectasias subsegmentarias lineales basal anteromedial izquierda, en lóbulo medio y língula. No se observan imágenes de condensación. Pequeños granulomas calcificados en segmento lateral de lóbulo medio y anterior LSD. Superficies pleurales y pericardio sin alteraciones. Corazón de tamaño normal. Grandes vasos mediastínicos de trayecto y calibre normales. No se observan linfonodos mediastínicos aumentados de tamaño. Cambios degenerativos de columna dorsal. Leve aumento de tamaño tiroideo.
Impresión: Bocio tiroideo